TOMOGRAFÍA COMPUTADA DE TÓRAX

HALLAZGOS:
Adquisición en espiración, con artefacto de movimiento respiratorio, que disminuye la calidad de imagen. Vía aérea principal permeable. Engrosamiento difuso de las paredes bronquiales. Oclusión por secreciones del bronquio intermedio. Ocupación por secreciones en los bronquios segmentarios del lóbulo inferior izquierdo. Enfisema paraseptal sustancial, con bulas en la base derecha de hasta 35 mm de espesor. Foco de condensación que compromete casi la totalidad del lóbulo inferior derecho. Banda atelectásica en el segmento basal anteromedial del lóbulo inferior izquierdo y áreas de relleno alveolar en los restantes segmentos basales del mismo lóbulo, así como en la periferia del LM. Opacidad nodular focal mixta, de predominio sólido, con áreas quísticas en su espesor de márgenes parcialmente definidos, de 27 mm en su eje mayor, ubicada en el segmento apicoposterior del LSI, contacta la cisura mayor izquierda. Derrame pleural laminar izquierdo y leve a derecha. En el receso pleural posteromedial basal derecho se observa un bolsillo de gas. Calcificaciones en el espesor del lóbulo inferior derecho. Grandes vasos mediastínicos permeables. Calcificaciones parietales aórticas y en troncos supraaórticos. Aneurisma sacular de la aorta descendente a la altura del bronquio fuente izquierdo, a este nivel el vaso mide 49 mm. No se observaron adenopatías según criterio de tamaño. Linfonodo calcificado hiliar derecho. Corazón de tamaño normal. Calcificaciones en arterias coronarias y leve derrame pericárdico. Secuela de fractura del 5to arco costal anterior derecho, no se observa lesiones óseas destructivas.

IMPRESIÓN DIAGNÓSTICA:
Condensación lobar inferior derecha, de segmentos basales del lóbulo inferior izquierdo y en la periferia del LM, con signos de obstrucción bronquial por secreciones, considerar neumonía aspirativa. Extenso enfisema pulmonar. Opacidad pulmonar focal en el lóbulo superior izquierdo, que puede ser de origen neoplásico. Leve hidroneumotórax derecho y derrame laminar izquierdo. Ateromatosis aortocoronaria, con aneurisma sacular de aorta descendente. Leve derrame pericárdico.